Informe de TC de tórax
Hallazgos: Arbol tráqueo bronquial principal permeable. Grandes vasos mediastínicos de calibre y trayecto normal. Con placas de ateromatosis cálcica. Pulmones adecuadamente insuflados, sin imágenes de condensación. Pequeña opacidad en vidrio esmerilado en el segmento posterior del LSD, asociado a algunas bronquiolectasias por tracción, compatible con fibrosis. Nódulo sólido de 3 mm. en el segmento basal lateral del lóbulo inferior derecho. Nódulo en relación a la cisura derecha de 6 mm. Fenómenos hipoventilatorios basales posteriores. No se observa linfonodos mediastínicos aumentados de tamaño. No se observa derrame pleural ni neumotórax. Corazón de tamaño normal. No se observa derrame pericárdico. Espondilosis dorsal.
Impresión diagnóstica: Nódulo en segmento basal lateral del lóbulo inferior derecho de características indeterminadas. Nódulo cisural derecho de características benignas. Ateromatosis aórtica.